TC de tórax

Descripción de hallazgos:
Se identifica un defecto de llene en la arteria pulmonar izquierda que se extiende hasta la bifurcación de los bronquios para los segmentos del lóbulo superior y hasta el bronquio para los segmentos basales del lóbulo inferior ipsilateral. Tronco de la arteria pulmonar de 29 mm de diámetro. Cámaras cardiacas de tamaño conservado, con relación VD/VI < 1. Ateromatosis aortocoronaria y de vasos supraaórticos. No se observan linfonodos mediastínicos aumentados de tamaño. No se identifica derrame pleural ni pericárdico. Árbol traqueo-bronquial principal permeable. No se observan imágenes de condensación. Se identifica retículo subpleural en todos los lóbulos pulmonares, con gradiente ápico basal, asociado a áreas de vidrio esmerilado de distribución peribroncovascular y bronquiolectasias por tracción. Fracturas costales izquierdas, de aspecto antiguo.

Impresión:
Signos de tromboembolismo pulmonar, sin dilatación de cámaras cardiacas derechas. Signos de enfermedad pulmonar difusa, con elementos de fibrosis. Ateromatosis aortocoronaria y de vasos supraaórticos. Fracturas costales izquierdas, de aspecto antiguo.